Tomografía computada de tórax
Hallazgos: Vía aérea principal permeable. No se observa imágenes de condensación. Fenómenos atelectásicos en los lóbulos inferiores. Enfisema paraseptal y centro-lobulillar bilateral de predominio en los lóbulos superiores. Algunos nódulos pulmonares bilaterales de hasta 4 mm. No se observa derrame pleural ni neumotórax. Grandes vasos mediastínicos de trayecto conservado, con placas de ateroma parcialmente calcificadas en aorta y tronco supraaórticos, especialmente en arteria carótida común izquierda. Corazón de tamaño normal. Calcificaciones en arterias coronarias. Linfonodos mediastínicos hiliares de tamaño normal. Fracturas costales bilaterales de aspecto antiguo.
Impresión: Pequeños nódulos pulmonares bilaterales de naturaleza indeterminada. Enfisema pulmonar. Ateromatosis cálcica aórtica y de troncos supraaórticos y de arterias coronarias.